TOMOGRAFÍA COMPUTADA DE TÓRAX
HALLAZGOS: Vía aérea principal permeable. No se observa focos de condensación ni nódulos pulmonares. Bandas parenquimatosas retráctiles y nódulos calcificados en los lóbulos superiores, de aspecto cicatricial. No se observa derrame pleural. Grandes vasos mediastínicos permeables. Placas de ateroma parcialmente calcificadas en la aorta descendente. Corazón aumentado de tamaño, por dilatación de las aurículas. Leve hipertrofia ventricular izquierda. No se observa derrame pericárdico. No se observa adenopatías según criterio de tamaño. Hernia diafragmática posterior derecha con contenido adiposo. Esqueleto torácico sin lesiones infiltrativas.
IMPRESIÓN: Sin evidencia de diseminación secundaria. Cardiomegalia, con dilatación de las aurículas. Ateromatosis aórtica.